TOMOGRAFÍA COMPUTADA DE TÓRAX
DESCRIPCIÓN DE HALLAZGOS: Árbol traqueo bronquial principal permeable. Persisten extensos focos de condensación en el lóbulo superior derecho y lóbulo inferior izquierdo, esta última ha aumentado de tamaño respecto a control previo. Persisten las condensaciones nodulares y los nódulos sólidos, en ambos campos pulmonares, con calcificaciones centrales y excéntricas, algunos de ellos de márgenes mal definidos espiculados. Algunos han aumentado de tamaño, particularmente la condensación de la língula. Múltiples quistes pulmonares, el mayor de ellos en el segmento apical del lóbulo superior derecho, mide 51 mm, asociado a opacidades en vidrio esmerilado que comprometen ambos campos pulmonares, la mayoría de ellas adyacentes a los focos de relleno alveolar. Persisten focos de relleno alveolar, principalmente a nivel del segmento apical del lóbulo superior derecho y del segmento lingular superior con respecto a examen previo. Engrosamiento septal de predominio basal derecho. Adenopatías mediastínicas, paratraqueales derechas, de hasta 20 mm de mayor tamaño con respecto a examen previo. Desarrollo de amplia circulación colateral en la pared torácica, hacia sistema acigos. Aorta de calibre y trayecto normal. Arteria pulmonar de calibre aumentado mide 38 mm. Corazón de tamaño aumentado, mayor que en el estudio anterior. Leve derrame pleural bilateral, mayor a izquierda, que no estaba presente en estudio anterior. No se observa neumotórax.
IMPRESIÓN DIAGNÓSTICA: El componente en vidrio esmerilado, quistes pulmonares y nódulos calcificados, es compatible con amiloidosis asociado a neumonia interstical linfoidea, y permanece estable. Las condensaciones pulmonares visibles previamente el lóbulo superior derecho e inferior izquierdo presentan por cambios y posiblemente se encuentra el mismo contexto de su enfermedad. No es posible descartar una infección sobreagregada. Leve derrame pleural bilateral. Adenopatías mediastínicas de mayor tamaño. Dilatación del tronco de la arteria pulmonar, compatible con hipertensión pulmonar. Cardiomegalia. Signos de congestión vascular pulmonar.